TC de tórax

Hallazgos:
Examen técnicamente adecuado, con buena opacificación de la arteria pulmonar y sus ramas. No se observan defectos de llene endovasculares en el árbol arterial pulmonar compatibles con trombos. Tronco de la arteria pulmonar de 33 mm de diámetro. Relación VD/VI mayor a 1. Linfonodos mediastínicos aumentados de tamaño, el mayor de ellos en ubicación pretraqueal, de 13mm. Corazón de tamaño normal. Superficies pleurales y pericardio sin alteraciones. Árbol traqueo-bronquial principal permeable con un bronquio traqueal a derecha, para segmento apical del LSD. Han aumentado las imágenes reticulares, bronquiectasias y bronquiolectasias por tracción en los segmentos anteriores de ambos lóbulos superiores, asociándose a áreas de panalización. Imágenes similares se observan en los segmentos basales de los lóbulos inferiores. Se han agregado múltiples focos de condensación, en ambos pulmones se observa además un patrón de atenuación en mosaico con algunas zonas de atenuación en vidrio esmerilado y algunas densidades centro lobulillares. Tiroides aumentada de tamaño con áreas nodulares. Aorta con calcificaciones parietales. Espondilosis dorsal.

Impresión:
Examen sin evidencias de tromboembolismo pulmonar. Enfermedad pulmonar difusa con zonas de fibrosis de distribución no consistente con UIP. La coexistencia con patrón en mosaico y densidades centrolobulillares hace plantear la posibilidad de una alveolitis extrínseca en etapa de fibrosis. Se ha agregado extenso compromiso multifocal con areas de condensación, vidrio esmerilado y opacidades centrolobulillares, plantean sobreinfeccion o menos probable exacerbación de alveolitis. Tiroides nodular. Ateromatosis aórtica.